Hallazgos:
Examen técnicamente adecuado, con buena opacificación de la arteria pulmonar y sus ramas principales. Pequeño defecto de llene central compatible con trombo en la arteria para el segmento basal posterior del lóbulo inferior derecho. Tronco de la arteria pulmonar de 21 mm de diámetro. Cámaras cardiacas de tamaño conservado, con relación VD/VI < 1. Algunas calcificaciones coronarias. Calcificaciones en la válvula aórtica. Grandes vasos mediastínicos sin alteraciones. Con algunas placas ateromatosas aórticas. Ganglio paratraqueal superior izquierdo y subcarinal de hasta 11 mm de diámetro menor. Linfonodos hiliares prominentes. No se identifica derrame pleural ni pericárdico. Árbol traqueo-bronquial principal permeable. Foco de relleno alveolar subpleural en segmento posterior del lóbulo superior derecho con área central de leve menor densidad. Bandas atelectásicas subsegmentarias bibasales, mayores a izquierda. sin imágenes de condensación ni nódulos. Esqueleto torácico sin lesiones.

Impresión diagnóstica:
Hallazgos compatibles con tromboembolismo pulmonar segmentario sin signos de sobrecarga derecha. Foco de relleno alveolar en el segmento posterior del lóbulo superior derecho que impresiona corresponder a un infarto pulmonar. Linfonodos hiliares o mediastínicos levemente aumentados de tamaño. Bandas atelectásicas subsegmentarias bibasales.